Tomografía computada de tórax
Hallazgos: Árbol traqueo-bronquial principal permeable. Pulmones adecuadamente insuflados, sin imágenes de condensación. Nódulos sólidos en relación a bandas atelectásicas subsegmentarias del lóbulo inferior izquierdo, de 5 a 4 mm, los cuales no han variado de tamaño. Nódulo en el segmento basal lateral de lóbulo inferior izquierdo, mide 4 mm, sin cambios significativos (imagen 206). Superficies pleurales y pericardio sin alteraciones. Corazón de tamaño normal. Calcificaciones coronarias y valvulares aórtico y mitral. Grandes vasos mediastínicos de trayecto y calibre normales. Ateromatosis cálcica aortica y de troncos supraaórticos. No se observan linfonodos mediastínicos mayores de 10 mm. Catéter de reservorio con su extremo distal en vena cava superior. Esqueleto torácico sin lesiones traumáticas ni infiltrativas evidentes.
Impresión: Nódulos pulmonares sin variación respecto a estudio previo.